Tomografía computada de tórax
Descripción de hallazgos: Árbol traqueo-bronquial principal permeable. Múltiples opacidades en vidrio esmerilado bilaterales, periféricas, en todos los lóbulos pulmonares, algunos de ellos redondeados y con algunos focos de condensación predominantemente en lóbulos inferiores. No se observa derrame pleural. Corazón de tamaño normal. Superficie pericárdica sin alteraciones. Grandes vasos mediastínicos de calibre conservados. No se observan linfonodos mediastínicos ni axilares mayores 10 mm. En el esqueleto torácico no se observan lesiones óseas destructivas. Cambios degenerativos dorsales.
Impresión: Neumopatía multifocal, hallazgos altamente sospechosos de neumonía por COVID 19.